INFORME DE TC DE TÓRAX
HALLAZGOS: Árbol traqueo-bronquial principal permeable. Pulmones adecuadamente insuflados. Se observa disminución de volumen y foco de condensación de aspecto atelectásico del lóbulo inferior izquierdo. Banda atelectásica en el lóbulo inferior derecho. Superficies pleurales y pericardio sin alteraciones. Corazón de tamaño aumentado. Grandes vasos mediastínicos de trayecto y calibre normales. No se observan linfonodos mediastínicos aumentados de tamaño. Múltiples fracturas costales desde el tercero hasta el noveno arco costal posterior izquierdo, sin signos de desplazamiento.
IMPRESIÓN DIAGNÓSTICA: Múltiples fracturas costales izquierdas según lo descrito. Foco de condensación atelectásica en el lóbulo inferior izquierdo. Banda atelectásica en el lóbulo inferior derecho.